Tomografía computada de tórax

Hallazgos:
Árbol tráqueo bronquial principal permeable. Remisión parcial de las imágenes de impactación mucosa en el lóbulo medio y lóbulo superior derecho y aparición de imágenes de este tipo en el segmento anterior del LSD. No se identifican imágenes de condensación. Aparición de pequeño nodulo de 3 mm en el segmento apical del LSD (imagen 28). Opacidades focales en vidrio esmerilado en el lobulo inferior derecho, sin cambios. No se observa derrame pleural. Pericardio sin alteraciones. Corazón de tamaño normal. Grandes vasos mediastinicos de calibre y trayecto conservados. Calcificaciones parietales de aorta y troncos supra aórticos. Tiroides discretamente aumentada de tamaño. No se observa linfonodos mediastínicos aumentados de tamaño. Esqueleto torácico sin lesiones óseas de aspecto traumático ni destructivo.

Impresión:
Enfermedad de la vía aérea caracterizada por impactación mucosa de bronquios subsegmentarios. Pequeño nodulo de aparición reciente en el lobulo superior derecho, posiblemente inflamatorio. Opacidades en vidrio esmerilado irregulares y periféricas a nivel de lóbulo inferior derecho, sin cambios significativos respecto a estudio previo.